Hallazgos:
Árbol traqueo-bronquial principal permeable. Pulmones adecuadamente insuflados, sin imágenes de condensación. Bandas atelectásicas en ambas bases pulmonares. Pequeño nódulo calcificado de 2 mm en el segmento anterior del lóbulo superior derecho y de 3 mm en el segmento anterior del lóbulo superior izquierdo. Superficies pleurales sin alteraciones. Corazón de tamaño normal. Grandes vasos mediastínicos de trayecto y calibre normales. No se observan linfonodos mediastínicos aumentados de tamaño. Esqueleto torácico sin lesiones. Nódulo tiroideo izquierdo. De forma incidental se observa esteatosis hepática moderada a severa.

Impresión:
Nódulo tiroideo izquierdo. Esteatosis hepática moderada a severa.